INFORME DE TC DE TÓRAX
HALLAZGOS: Se obtuvo una representación adecuada del territorio arterial pulmonar mediante la inyección de medio de contraste endovenoso. El tronco de la arteria pulmonar se observa aumentado de calibre hasta 31 mm. No hay defectos de llene, siendo valorable hasta el nivel segmentario. No observo arterias ocluidas ni dilatadas. Las arterias bronquiales son de calibre normal. Aorta torácica de calibre normal. Corazón de tamaño normal, no hay alteración en pericardio. No hay derrame pleural. La densidad tomográfica del parénquima pulmonar se encuentra dentro de lo normal. El árbol traqueobronquial principal permeable. Llamativos cambios degenerativos de la columna dorsal baja.
IMPRESIÓN: Examen sin evidencia de tromboembolismo pulmonar.